Tomografía computada de tórax
Antecedentes clínicos: Cáncer renal.
Descripción de hallazgos: Vía aérea central principal permeable. No identifico focos de condensación ni nódulos mayores de 3 mm. Bandas atelectásicas basales posteriores. Corazón de tamaño normal. Aorta torácica ascendente de calibre normal. Leve dilatación del arco aórtico y aorta descendente, que alcanzan diámetros de 37 mm y 33 mm respectivamente. Fina calcificación en el arco. Arteria subclavia derecha aberrante como variante anatómica. Tronco arterial pulmonar de calibre normal. Pericardio fino, sin derrame. Superficies pleurales sin alteraciones. Pequeña adenopatía en cadena mamaria interna izquierda de 6 mm. Restantes linfonodos mediastínicos e hiliares menores de 10 mm. Esqueleto torácico sin lesiones infiltrativas evidentes.
Impresión diagnóstica: Dilatación del arco aórtico y de aorta descendente. Pequeña adenopatía en cadena mamaria interna izquierda, indeterminada.